TOMOGRAFÍA COMPUTADA DE TÓRAX

ANTECEDENTES CLÍNICOS:
ESP. Disnea + lipotimia.

DESCRIPCIÓN DE HALLAZGOS:
Examen técnicamente adecuado con buena opacificación de la arteria pulmonar. No se identifican defectos de llene en el árbol arterial pulmonar sugerente de trombos. Tronco de la arteria pulmonar de calibre normal, mide 17 mm de diámetro. Cámaras cardíacas de tamaño conservado, con relación VD/VI menor a 1. Grandes vasos mediastínicos sin alteraciones. No se observan linfonodos mediastínicos aumentados de tamaño. Superficies pleurales y pericardio sin alteraciones. Árbol traqueo-bronquial principal permeable. No se observan imágenes de condensación ni nódulos sospechosos. Esqueleto torácico sin lesiones traumáticas ni destructivas.

IMPRESIÓN DIAGNÓSTICA:
Examen sin evidencias de tromboembolia pulmonar.